Hallazgos:
Tráquea y bronquios principales permeables. Opacidades en vidrio esmerilado, algunas condensantes en todos los lóbulos pulmonares, de predominio periférico. Atelectasia-condensación casi completa de ambos lóbulos inferiores, permaneciendo ventilados parcialmente los segmentos superiores de ambos lóbulos. Superficies pleurales y pericardio sin alteraciones. Corazón de tamaño normal. Grandes vasos mediastínicos de calibre y trayecto conservado. Leve ateromatosis cálcica del arco aórtico. No se identifican adenopatías mediastínicas. Esqueleto torácico sin lesiones traumáticas ni destructivas. Ascenso del hemidiafragma derecho. Disminución de la densidad del parénquima hepático de los segmentos posteriores.

Impresión:
Hallazgos sospechosos de neumonía COVID 19. Atelectasia - condensación de ambos lóbulos inferiores. Considerar además una sobreinfección agregada. Ascenso del hemidiafragma derecho. Leve ateromatosis del arco aórtico. Esteatosis hepática focal.